Tomografía computada de tórax
Descripción de hallazgos: Tráquea y bronquios permeables, de calibre conservado. Parénquima pulmonar de estructura normal, sin focos de condensación ni nódulos sospechosos. Superficies pleurales normales, sin derrame. Grandes vasos de trayecto y calibre conservado. Corazón de tamaño normal. Pericardio sin alteraciones. Linfonodos hiliares y mediastínicos de tamaño normal. Nódulo tiroideo izquierdo de 5 mm.
Impresión: Examen sin hallazgos sugerentes de diseminación secundaria en el tórax.